TC DE TÓRAX

HALLAZGOS:
Raíz aórtica, aorta descendente y descendente de calibre normal, sin imágenes de disección. Territorio vascular pulmonar normal. No se observan focos de condensación ni nódulos pulmonares. Tráquea y bronquios principales permeables.

IMPRESIÓN:
Examen sin hallazgos de disección de aorta torácica.